Tomografía computada de tórax
Descripción de hallazgos: Vía aérea principal permeable. Leve engrosamiento del intersticio axial bilateral. Vidrio esmerilado parcheado bilateral de predominio perihiliar, mayor en los lóbulos inferiores. No se observa nódulos pulmonares de aspecto sospechoso. Derrame pleural bilateral moderado, con densidad de agua, sin signos de organización. Grandes vasos mediastínicos de calibre conservado. Placas de ateroma cálcicas en el arco aórtico y aorta descendente, mínimo compromiso cálcico de la raíz aórtica. También hay calcificaciones en el origen de los troncos supraaórticos. Corazón de tamaño normal, no se observa derrame pericárdico. Extensas calcificaciones en todas las arterias coronarias. No se observa adenopatías. Esqueleto torácico sin lesiones infiltrativas. Disminución difusa de la densidad hepática, compatible con esteatosis.
Impresión: Moderado derrame pleural bilateral. Vidrio esmerilado bilateral, que puede corresponder a edema pulmonar o ser de origen inflamatorio. Ateromatosis aortocoronaria.